Tomografía computada de tórax
Descripción de hallazgos: Árbol traqueo-bronquial principal permeable. Leve dilatación bronquial del segmento basal posterior del lóbulo inferior derecho y algunas calcificaciones en relación a bronquios subsegmentarios del segmento basal medial del lóbulo inferior derecho. Atelectasia del lóbulo medio asociado a bronquiectasias cilíndricas. Además se identifican otras bandas atelectásicas bibasales, siendo mayores a izquierda y opacidades subpleurales en ambos lóbulos superiores, de aspecto residual. No se observan nódulos mayores a 3 mm. Nódulo calcificado basal posterior derecho asociado a bandas de aspecto cicatricial. Pequeño quiste paraseptal basal derecho de aspecto enfisematoso. No se observa derrame pleural ni pericárdico. Corazón de tamaño normal. Placas calcificadas en el plano valvular aórtico y extensas calcificaciones en vasos coronarios. Áreas de reemplazo adiposo hacia la región apical y en pared posterolateral del ventrículo izquierdo. Aorta torácica de calibre conservado. Placas parietales calcificadas aórticas y en troncos supraaórticos. Tronco de la arteria pulmonar de calibre normal. No se observan linfonodos mediastínicos mayores de 10 mm. Esqueleto torácico sin lesiones infiltrativas ni destructivas evidentes. Nódulos tiroideos bilaterales, con uno derecho parcialmente calcificado.
Impresión: Estudio sin evidencia diseminación torácica de primario conocido. Bronquiectasias izquierdas. Ateromatosis aórtica y de troncos supraaórticos. Enfermedad ateromatosa de vasos coronarios, con signos sugerentes de infarto miocárdico antiguo. Nódulos tiroideos.